INFORME DE TC DE TÓRAX

HALLAZGOS:
Adecuado contraste a nivel de arteria pulmonar y ramas segmentarias. No se observa defectos de llene sugerentes de trombos. Arteria pulmonar a nivel de la bifurcación de calibre normal. Cámaras cardiacas de tamaño normal, sin desviación de septo y con relación VD/VI menor a 1. Calcificaciones en arterias coronarias. Aorta permeable y de calibre conservado, con placas de ateroma calcificadas parietales y en troncos supraaórticos, especialmente en arteria subclavia izquierda. Linfonodos paratraqueales superiores derechos aumentados de tamaño hasta 11 mm. Árbol tráqueo-bronquial principal permeable con algunas secreciones en el lumen de tráquea y bronquios fuentes. Engrosamiento de las paredes bronquiales bilateral. Pequeño foco de relleno alveolar en la periferia del segmento lateral de l lóbulo medio. Densidades nodulares y micronodulales centrolobulillares bilaterales, algunas con disposición en árbol en brote, especialmente en el lóbulo medio y lóbulo inferior izquierdo. Banda atelectásica basal derecha. Leve engrosamiento septal y del intersticio axial bilateral. Masa de contornos lobulados y realce heterogéneo en la región central del segmento superior del lóbulo inferior derecho, que mide aproximadamente 31 x 23 mm. No se observa derrame pleural ni neumotórax. Tiroides aumentada de tamaño a expensas de un gran nódulo heterogéneo a derecha que mide aproximadamente 44 x 34 mm, de bordes bien definidos, con algunas calcificaciones, que desplaza a la tráquea hacia izquierda y que se extiende al mediastino superior, asociado a otras imágenes nodulares más pequeños Catéter venoso subclavio derecho con extremo insinuado en aurícula derecha. Engrosamiento y aumento de volumen y densidad de las partes blandas adyacentes a reservorio en pared torácica anterior izquierda. Moderada cantidad de líquido libre peritoneal.

IMPRESIÓN:
Examen sin evidencias para tromboembolismo pulmonar. Pequeño foco de relleno alveolar en el lóbulo medio asociado a densidades nodulares centrolobulillares pulmonares bilaterales, posiblemente de naturaleza inflamatoria-infecciosa. Algunos signos de edema intersticial pulmonar. Masa pulmonar derecha de naturaleza indeterminada. Bocio nodular endotorácico. Ateromatosis cálcica aórtica, de troncos supraaórticos y de arterias coronarias.